Descripción de hallazgos: Examen técnicamente adecuado, con buena opacificación de la arteria pulmonar y sus ramas. No se observa defectos de llene sugerentes de trombos. Leve dilatación del tronco de la arteria pulmonar, mide 31 mm. Leve dilatación de la aurícula y ventrículo derechos, con relación VD/VI < a 1. Restantes grandes vasos mediastínicos sin alteraciones. Adenopatías hiliares derechas de hasta 10 mm, de aspecto reactivo. No se observa adenopatías mediastínicas. Superficies pleurales y pericardio sin alteraciones. Vía aérea central permeable. Extensas condensaciones y focos parcheados en vidrio esmerilado predominantemente periféricos, algunos de ellos asociados a engrosamiento septal con aspecto de empedrado, que comprometen todos los lóbulos pulmonares. No se observa lesiones óseas agresivas. Cambios degenerativos en columna cervical media y dorsal baja.
Impresión: Sin evidencia de tromboembolismo pulmonar. Signos tomográficos de hipertensión pulmonar. Hallazgos pulmonares altamente sugerentes de neumonía por COVID-19.